Antecedentes:
Sepsis severa más bacteriemia.

Hallazgos:
Examen limitado por artefacto de movimiento respiratorio y adquisición en espiración. Vía aérea principal permeable. No se observa focos de condensación ni nódulos de carácter sospechoso. Derrame pleural laminar derecho. Atelectasias segmentarias bibasales. Grandes vasos mediastínicos permeables y de calibre conservado. Placas de ateroma parietales aórticas. Corazón de tamaño normal. No se observa derrame pericárdico. No se observa adenopatías. Esqueleto torácico sin lesiones infiltrativas.

Impresión:
Ateromatosis aórtica.